Informe de TC de tórax
Hallazgos: Aorta torácica de calibre y trayecto conservados en todos sus segmentos, sin engrosamientos parietales ni flap de disección. Medidas de la aorta: Segmento Medida (mm) Anillo valvular aórtico 24 Porción sinusal 33 Unión sino-tubular 24 Aorta ascendente proximal 28 Aorta ascendente distal 31 Arco aórtico transverso 29 Arco aórtico distal 28 Istmo 23 Aorta descendente 20 Aorta infradiafragmática 21 Tronco de la arteria pulmonar de 29 mm de diámetro. Corazón de tamaño normal. Linfonodos mediastínicos de tamaño normal. Superficies pleurales y pericardio sin alteraciones. Árbol traqueo-bronquial principal permeable. Atelectasias subsegmentarias bilaterales. Pulmones sin imágenes de condensación ni nódulos sospechosos. Esqueleto torácico sin lesiones traumáticas ni infiltrativas.
Impresión diagnóstica: Examen sin hallazgos significativos.